Descripción de hallazgos:
Árbol traqueo-bronquial principal permeable. Múltiples focos de condensación y áreas de vidrio esmerilado parcheadas de distribución central y periférica que comprometen todos los lóbulos pulmonares con mayor compromiso hacia los lóbulos inferiores. No se identifica derrame pleural ni pericárdico. Corazón de tamaño normal. Grandes vasos mediastínicos de trayecto y calibre normales. Ateromatosis aórtica. No se identifican linfonodos mediastínicos mayores de 10 mm. Esqueleto torácico sin lesiones de aspecto agresivo. En los segmentos visibles del abdomen se identifica signos cirrosis hepática. Ascenso del fondo gástrico al mediastino posterior.

Impresión:
Neumonía multifocal con patrón típico para COVID-19. Ateromatosis aórtica. Cirrosis hepática. Hernia hiatal.